TOMOGRAFÍA COMPUTADA DE TÓRAX

DESCRIPCIÓN DE HALLAZGOS:
Examen con artefacto de movimiento respiratorio. Examen técnicamente adecuado, con buena opacificación de la arteria pulmonar y sus ramas. No se observan defectos de llene en el árbol arterial pulmonar compatibles con trombos. Tronco de la arteria pulmonar de 26 mm de diámetro. Cámaras cardiacas de tamaño conservado, con relación VD/VI < 1. Adenopatías hiliares bilaterales, el de mayor tamaño a derecha mide 26 mm No se observan linfonodos mediastínicos aumentados de tamaño. Ateromatosis cálcica del arco aórtico y de los vasos supraaórticos. No se observa derrame pleural ni pericárdico. Árbol traqueo-bronquial principal permeable. Múltiples nódulos pulmonares sólidos, mayor a derecha. Opacidades reticulares sub pleurales bilaterales, de predominio en el segmento posterior de lóbulo superior derecho.

IMPRESIÓN:
Examen sin evidencia tromboembolismo pulmonar. Múltiples nódulos pulmonares sólidos bilaterales, con adenopatías hiliares bilaterales. Considerar localización secundaria. Opacidades reticulares subpleurales bilaterales. Ateromatosis cálcica del arco aórtico y de los vasos supraaórticos